TC DE TÓRAX
DESCRIPCIÓN DE HALLAZGOS: Árbol traqueo bronquial principal permeable. Pulmones sin imágenes de condensación. Densidades lineales de aspecto residual en ambos pulmones. Tenues opacidades de distribución peribronquiolar en lóbulos inferiores de aspecto inflamatorio ¿microaspiracion? Pequeños nódulos pulmonares visualizados en examen anterior sin cambios significativos. Superficie pleural y pericardio sin lesiones. Corazón de tamaño normal. 2201580,0 Grandes vasos mediastínicos son de calibre normal. Como variante anatómica la arteria carótida común izquierda nace del tronco braquiocefálico. Placas calcificadas en arco aórtico y aorta descendente. Linfonodos mediastínicos de tamaño normal. 6406135,3 Cambios post quirúrgicos de esofagectomía y ascenso gástrico, con anastomosis esofagogástrica a nivel de T3. Abundante contenido alimentario en el trayecto gástrico intratorácico, lo que determina dilatación gástrica progresiva hacia caudal, de hasta 85 x 50 mm. y atelectasias pasivas en segmentos pulmonares adyacentes. Fractura del cuerpo vertebral por aplastamiento de la 90 vértebra dorsal, disminución de altura del cuerpo vertebral T5 y secuelas de fractura del cuerpo del esternón, sin cambios con respecto a estudio previo. No se observan lesiones óseas de aspecto infiltrativas. Clips quirúrgicos en lecho vesicular.
IMPRESIÓN: Cambios postquirúrgicos intratorácicos de esofagectomía y ascenso gástrico. Ateromatosis aórtica.